Informe de TC de tórax
Descripción de hallazgos: Árbol traqueo-bronquial principal permeable. Pulmones adecuadamente insuflados, sin imágenes de condensación. Nódulo en vidrio esmerilado en el segmento basal posterior del lóbulo inferior izquierdo de 9 mm de diámetro mayor. Otro nódulo de 6 mm visible en el lóbulo superior derecho (imagen 49), también sin cambios. Superficies pleurales y pericardio sin alteraciones. Corazón de tamaño normal. Grandes vasos mediastínicos de trayecto y calibre normales. No se observan linfonodos mediastínicos aumentados de tamaño. Esqueleto torácico sin lesiones traumáticas ni infiltrativas evidentes.
Impresión: Nódulo subsólido persistente izquierdo, el que no ha presentado cambios respecto a estudio previo.